Hallazgos: Árbol traqueo-bronquial principal permeable. Pulmones adecuadamente insuflados, sin imágenes de condensación ni nódulos sospechosos. Pequeño foco de vidrio esmerilado segmento basal posterior del lóbulo inferior derecho, inespecíficos. Superficies pleurales y pericardio sin alteraciones. Corazón de tamaño normal. Ateromatosis cálcica de arterias coronarias. Grandes vasos mediastínicos de trayecto y calibre normales. Ateromatosis cálcica en arco aórtico. No se observan linfonodos mediastínicos aumentados de tamaño. Esqueleto torácico sin lesiones traumáticas ni infiltrativas evidentes. Nódulo tiroideo derecho de 31 mm.
Impresión diagnóstica: Pequeño foco de vidrio esmerilado basal posterior derecho, posiblemente inflamatorio. Nódulo tiroideo derecho.